Tomografía computada de tórax

Hallazgos:
Tráquea y bronquios principales permeables. Han aumentado significativamente las múltiples opacidades y nódulos en vidrio esmerilado mal definidos bilaterales, de predominio peribroncovascular, identificando también algunos pequeños focos de condensación. En relación a los focos de opacidad en vidrio esmerilado en lóbulos superiores se asocia leve engrosamiento septal liso. Leve derrame pleural bilateral mayor a derecha, ambos de menor cuantía con respecto estudio previo. Atelectasias subsegmentarias basales derechas. Engrosamiento del plano de la cisura mayor. Superficie pericárdica sin alteraciones. Corazón aumentado de tamaño. Grandes vasos mediastínicos de trayecto y calibre habituales. Escasas placas de ateroma calcificadas en aorta. No se observan linfonodos mediastínicos mayores de 10 mm. Hernia hiatal por deslizamiento. Catéter venoso central de curso subclavio izquierdo con extremo distal en aurícula derecha. Persisten los cambios de aspecto edematoso de las partes blandas de la pared toracoabdominal Resto sin cambios.

Impresión:
Opacidades mal definidas y nódulos en vidrio esmerilado bilaterales, con algunos pequeños focos de condensación que impresionan de origen inflamatorio-infeccioso. Algunas imágenes sugieren también signos de congestión pulmonar sobreagregada. Leve derrame pleural, de menor cuantía.